INFORME DE TC DE TÓRAX

HALLAZGOS:
Se logra adecuado contraste a nivel de arteria pulmonar y ramas segmentarias. No se observan defectos de llene sugerentes de trombos. Arteria pulmonar de calibre normal, mide 21 mm. Cámaras cardiacas de tamaño normal, con relación VD/VI menor a 1. Árbol tráqueo-bronquial principal permeable. Grandes vasos mediastínicos de trayecto y calibre normales. Pulmones bien insuflados, sin imágenes de condensación. Nódulo subpleural de 3 mm en segmento basal posterior derecho, que probablemente corresponda a linfonodo subpleural. No se observa derrame pleural ni neumotórax. No se observa linfonodos mediastínicos aumentados de tamaño. No se identifica imágenes de fractura en algoritmo óseo.

IMPRESIÓN:
Examen negativo para tromboembolismo pulmonar.